DESCRIPCIÓN DE HALLAZGOS: Árbol tráqueo-bronquial principal permeable. Grandes vasos mediastínicos de trayecto y calibre normal. Aorta ascendente de 31 mm, descendente de 26 mm y tronco de la arteria pulmonar de 29 mm. Ateromatosis calcica aórtica en porción descendente y cayado. Pulmones bien insuflados. Imágenes de retículo periférico y engrosamiento septal en lóbulo medio y ambos lóbulos inferiores, asociados a bronquiolectasias por tracción sugerente de fibrosis. No se observa panal de abeja. Áreas de vidrio esmerilado mayor en base pulmonar derecha. Nódulo de 4 mm en segmento basal posterior derecho. Nódulo de 6 mm en segmento basal posterior izquierdo. No se observa derrame pleural. No se observa linfonodos mediastínicos aumentados de tamaño. Corazón de tamaño normal.
IMPRESIÓN DIAGNÓSTICA: Enfermedad intersticial pulmonar difusa, con elementos de fibrosis, sin características típicas de UIP. Pequeños nódulos pulmonares de naturaleza indeterminada. Ateromatosis aórtica.